Hallazgos:
Corazón de tamaño normal. Cámaras cardiacas de morfología conservada. No se observan imágenes sugerentes de trombos ni procesos expansivos. Las porciones visibles de la válvula mitral y aórtica no presentan alteración. Aorta de calibre y morfología conservada. Vasos supraaórticos de calibre normal. En el territorio vascular pulmonar no se observan malformaciones ni defectos de llene. Parénquima pulmonar sin alteraciones.

Impresión:
Angiotomografía de tórax sin hallazgos significativos.